Tomografía computada de tórax
Descripción de hallazgos: Árbol tráqueo-bronquial principal permeable. Discreto aumento de grosor de las paredes bronquiales en todos los lobulos pulmonares y dilatación cilíndrica de algunos bronquios subsegmentarios Grandes vasos mediastínicos de trayecto y calibre normal. Han desaparecido las opacidades pulmonares focales en vidrio esmerilado visibles en exámenes previos. No se observa derrame pleural. No se observa linfonodos mediastínicos aumentados de tamaño. Corazón de tamaño normal.